HALLAZGOS: Examen con artefacto de movimiento durante toda la adquisición. Árbol tráqueo-bronquial principal permeable. Grandes vasos mediastínicos de trayecto y calibre normal. Pulmones hipoinsuflados, con atelectasia pasiva de lóbulo medio e inferior derecho secundario a severo derrame pleural no loculado, homogéneo, sin evidencias de nódulos o engrosamiento de la pleura. Opacidades en vidrio esmerilado parcheadas en lóbulo superior izquierdo. No se observan linfonodos mediastínicos aumentados de tamaño. Corazón de tamaño normal. Esqueleto torácico sin alteraciones. Bocio nodular. En cortes de abdomen superior se observan signos de daño hepático crónico con hipertensión portal caracterizado por varices esofágicas, esplenomegalia y ascitis.
IMPRESIÓN: Derrame pleural derecho moderado a severo, sin signos de tabicación. Atelectasia pasiva de lóbulo medio e inferior derecho, asociado al derrame. Opacidades en vidrio esmerilado en lóbulo superior izquierdo que pueden estar en contexto inflamatorio. Bocio nodular. Signos de daño hepático crónico con hipertensión portal.